Informe de TC de tórax

Hallazgos:
Adecuado contraste de la arteria pulmonar y sus ramas, no se identifica defectos de llenado sugerentes de trombos. El tronco de la arteria pulmonar mide 30 mm. Corazón aumentado de tamaño a expensas de las cámaras izquierdas, con dilatación del VI, especialmente la región apical. No se observa derrame pericárdico. Calcificaciones en arterias coronarias. Aorta torácica permeable, con placas de ateroma calcificadas y no calcificadas parietales, algunas ulceradas en el arco. Troncos supraaórticos permeables. Derrame pleural bilateral moderado, sin signos de loculación, con densidad de agua. Linfonodos paratraqueales superiores e inferiores derechos, paraaórticos, subcarinales e hiliares bilaterales levemente aumentados de tamaño hasta 12 mm. Vía aérea principal permeable. Enfisema paraseptal sustancial y centrolobulillar moderado a confluente. Extensos focos de relleno alveolar que comprometen la región posterior de los lóbulos superiores y, en menor medida, en los segmentos superior de los lóbulos inferiores. Atelectasias parciales bibasales. Engrosamiento septal liso leve y acentuado del intersticio axial bilateral. No se observa lesiones óseas de carácter agresivo. Leve enfisema de partes blandas de la región pectoral superior izquierda. Nódulo hipodenso de 14 mm en el polo superior del riñón izquierdo, posiblemente quiste.

Impresión:
Sin evidencias de tromboembolismo pulmonar. Signos de congestión pulmonar. Moderado derrame pleural bilateral. Cardiomegalia. Ateromatosis aortocoronaria. Adenopatías mediastínicas. Enfisema pulmonar y focos de relleno alveolar bilaterales.